Tomografía computada de tórax
Descripción de hallazgos: Vía aérea principal permeable, con calcificación de los cartílagos traquebronquiales. Condensación - atelectasia completa del lóbulo inferior derecho y parcial del lóbulo medio, secundarias a severo derrame pleural ipsilateral. En el lóbulo superior derecho se observa algunas opacidades en vidrio esmerilado peribroncovasculares y perihiliares, mal definidas. No se identifica nódulos pulmonares mayores de 5 mm. No se observa derrame pleural izquierdo ni pericárdico. Corazón levemente aumentado de tamaño con crecimiento auricular izquierdo. Calcificaciones pericárdicas y de los planos valvulares mitral y aórtico. Grandes vasos mediastínicos de calibre normal. Ateromatosis calcificada aortocoronaria y de vasos supraaórticos. Linfonodos mediastínicos prominentes. Esqueleto torácico sin lesiones infiltrativas. Adenopatías en el ligamento gastrohepático, de hasta 11 mm de diámetro menor. Estómago poco distendido, de pared no evaluable.
Impresión: Severo derrame pleural derecho asociado a condensación - atelectasia total del lóbulo inferior derecho y parcial del lóbulo medio. Ateromatosis calcificada aortocoronaria y de vasos supraaórticos. Leve cardiomegalia. Adenopatías del ligamento gastrohepático, de naturaleza indeterminada.